INFORME DE TC DE TÓRAX
ANTECEDENTES CLÍNICOS: Neoplasia de colon. Control. Se cuenta con tomografía previa para comparar, la última de diciembre de 1016.
DESCRIPCIÓN DE HALLAZGOS: Tráquea y bronquios permeables, de calibre conservado. Atelectasia parcial del lóbulo medio, sin un factor obstructivo visible en este estudio. No se observan focos de condensación ni nódulos sospechosos. Ha aumentado el derrame pleural derecho al comparar con estudio anterior. No se observan signos de tabicación ni engrosamientos nodulares de la pleura. Derrame pleural izquierdo leve, que no estaba presente en el estudio anterior. Aorta torácica de calibre conservado. Aumento de calibre del tronco la arteria pulmonar, mide 36 mm. Placas de calcio en la pared aórtica y arterias coronarias. Corazón aumentado de tamaño. Electrodos marcapasos sin cambios de posición. Persisten signos de trombosis crónica del tronco venoso braquiocefálico izquierdo. Persiste disminución de calibre de la vena cava superior, aunque menor que en estudio de Junio. Vía venosa en vena cava superior. No se observan adenopatías hiliares o mediastínicas. Linfonodos cervicales inferiores y axilares normales. No se observan lesiones destructivas o infiltrativas. Suturas metálicas esternales.
IMPRESIÓN: Aumento del derrame pleural derecho y aparición de leve derrame en el lado izquierdo. Atelectasia parcial del lóbulo medio. El resto del estudio sin variaciones.